TOMOGRAFÍA COMPUTADA DE TÓRAX

DESCRIPCIÓN DE HALLAZGOS:
Vía aérea principal permeable. Tubo traqueal a 44 mm de la carina. Han disminuido los focos de condensación y vidrio esmerilado bilaterales, persistiendo tenue vidrio esmerilado en el pulmón izquierdo, con algunas bandas parenquimatosas y pequeños focos de relleno alveolar en los segmentos posterior del lóbulo superior derecho y lateral del lóbulo medio. Derrame pleural derecho moderado, con un lóculo en el lóbulo medio de aproximadamente 36 mm de espesor, presenta algunas burbujas de gas en su interior y realce difuso de la superficie pleural. No se observa derrame pleural izquierdo. Grandes vasos mediastínicos permeables y de calibre conservado. Corazón de tamaño normal, no se observa derrame pericárdico. No se identificaron adenopatías. Sonda enteral avanzada a abdomen. Catéteres centrales sin cambios de posición. Se instalado catéter central de inserción periférica derecho con extremo distal en vena cava superior. Dos tubos pleurales a derecha, uno con extremo en la región anterior del espacio pleural y otro posteromedial a la altura del cayado de la vena ácigos. Sin lesiones óseas de carácter agresivo. Leve enfisema de partes blandas en la pared torácica derecha

IMPRESIÓN:
Derrame pleural derecho moderado complicado. Disminución del compromiso pulmonar bilateral.